Informe de TC de tórax

Descripción de hallazgos:
Árbol traqueo-bronquial principal permeable. Área focal de vidrio esmerilado en el segmento basal lateral del lóbulo inferior derecho. Otro pequeño foco de vidrio esmerilado, de hasta 4 mm es visible en el segmento basal posterior del lóbulo inferior izquierdo. No se identifican imágenes de condensación ni nódulos sospechosos.. Superficies pleurales y pericardio sin alteraciones. Corazón de tamaño normal. Grandes vasos mediastínicos de trayecto y calibre normales. No se observan linfonodos mediastínicos aumentados de tamaño. Esqueleto torácico sin lesiones.

Impresión:
Hallazgos descritos pueden corresponder a focos de neumopatía por germen atípico y se consideran indeterminados para neumonía COVID19